TC de tórax
Hallazgos: Estudio limitado por adquisición en espiración y artefacto de movimiento respiratorio. Tráquea y grandes bronquios permeables, de calibre normal. Pulmones hipoinsuflados con opacidades de aspecto atelectásico en lóbulos inferiores. Engrosamiento liso de septos interlobulillares, consistente con congestión pulmonar. En la periferia del lóbulo inferior derecho se observa una imagen cavitaria irregular, comunicada a la vía aérea, de aproximadamente 25 mm, posiblemente bronquiectasia focal. Bulla de paredes finas aisladas en lóbulo inferior izquierdo. Ateromatosis cálcica nódulo del arco y el segmento descendente aorta torácica. Moderada calcificación coronaria. Adenopatía mediastínica pre vascular de 11 mm. Derrame pleural bilateral de leve cuantía. No observo derrame pericárdico. No observo lesiones óseas destructivas. Vía venosa central yugular derecha con extremo en vena cava superior. Glándula tiroides aumentada de tamaño, de aspecto nodular, con calcificaciones.
Impresión: Derrame pleural bilateral leve. Ateromatosis aórtica y coronaria. Adenopatía mediastínica, inespecífica. Bocio nodular. Signos de congestión pulmonar.